Descripción de hallazgos: Examen técnicamente adecuado, con buena opacificación de la arteria pulmonar y sus ramas. Defecto de llene central, asociado a dilatación de la arteria segmentaria basal lateral del LID. Tronco de la arteria pulmonar de 25 mm de diámetro. Cámaras cardiacas de tamaño conservado, con relación VD/VI < 1. Grandes vasos mediastínicos sin alteraciones. No se observan linfonodos mediastínicos aumentados de tamaño. Superficies pleurales y pericardio sin alteraciones. Árbol traqueo-bronquial principal permeable. No se observan imágenes de condensación ni nódulos sospechosos. Quiste enfisematoso de 14 mm basal derecho. Esqueleto torácico sin lesiones traumáticas ni infiltrativas evidentes.
Impresión diagnóstica: Tromboembolismo pulmonar segmentario basal derecho, de aspecto agudo,sin signos de sobrecarga ventricular. Nota: Se avisa a [NOMBRE] enfermera de servicio ORL 13:10 del 8/1/16